TC de tórax
Hallazgos: Arbol tráqueo bronquial principal permeable. Pequeñas bronquiectasias cilíndricas en el lóbulo inferior izquierdo. No se observan focos de condensación. Disminución de volumen de lóbulo inferior izquierdo asociado a bandas parenquimatosas densas de aspecto cicatricial. Finas bandas atelectásicas basales derechas. No se observan focos de condensación. Pequeños nódulos pulmonares bilaterales menores de 4 mm No se observa derrame pleural. Grandes vasos mediastínicos de trayecto y calibre normales. Ateromatosis calcificada de aorta y troncos supraaórticos. Cavidades cardíacas de tamaño normal. Calcificaciones en arterias coronarias. Linfonodo paraaórtico izquierdo de 8 mm. Pequeño nódulo en el lóbulo tiroídeo izquierdo de 5 mm. Hernias diafragmáticas posteriores bilaterales con contenido adiposo y pequeña hernia hiatal.
Impresión diagnóstica: Atelectasia parcial y cambios de aspecto residual en lóbulo inferior izquierdo. Pequeños nódulos pulmonares bilaterales de naturaleza indeterminada. Ateromatosis cálcica aórtica, de troncos supraaórticos y de arterias coronarias.